Hallazgos:
Examen técnicamente adecuado, con buena opacificación de la arteria pulmonar y sus ramas. No se observan defectos de llene en el árbol arterial pulmonar compatibles con trombos. Tronco de la arteria pulmonar de 25 mm de diámetro. Cardiomegalia a expensas de dilatación de ambas aurículas, con relación VD/VI < 1. Ateromatosis aórtica y de vasos supraaórticos. El resto de los grandes vasos mediastínicos no presentan alteraciones. Adenopatías mediastínicas aumentadas en número y tamaño de hasta 10 mm e hiliares izquierdas de hasta 11 mm de diámetro menor. No se observa derrame pleural ni pericárdico. Árbol traqueo-bronquial principal permeable. Leve retículo subpleural bilateral, asociado a bronquiectasias por tracción principalmente en el lóbulo inferior izquierdo. Imagen de condensación lingular, asociado a áreas parcheadas de vidrio medio del lóbulo superior izquierdo. Otra imagen de condensación de menor tamaño se observa en el lóbulo inferior izquierdo. No se identifican nódulos pulmonares sospechosos. Cambios degenerativos de columna dorsal.

Impresión:
Examen sin evidencia de tromboembolismo pulmonar. Condensación lingular y lóbulo inferior izquierdo, sugerente de proceso inflamatorio-infeccioso. Adenopatías mediastínicas e hiliares izquierdas, pueden tener origen reactivo. Leve retículo subpleural bilateral asociado a bronquiectasias por tracción, puede deberse a un enfermedad pulmonar difusa con elementos de fibrosis. Cardiomegalia a expensas de dilatación biauricular. Ateromatosis aórtica y de vasos supraaórticos.